Informe de TC de tórax

Antecedentes:
Cáncer esófago etapa I operado 2016. Seguimiento. Se cuenta con estudio de junio de 2017.

Hallazgos:
Árbol traqueobronquial principal permeable. No se observa imágenes de condensación ni nódulos sospechosos. Tenues opacidades en vidrio esmerilado centrolobulillares en los segmentos anterior y posterior del lóbulo superior derecho. Enfisema paraseptal buloso en lóbulos superiores. Superficies pleurales y pericardio sin alteraciones. Corazón de tamaño normal. Grandes vasos mediastínicos de calibre y trayecto conservado. Algunos linfonodos mediastínicos menores de 10 mm aunque de tamaño algo mayor que en examen previo. Ascenso gástrico al tórax, con anastomosis esófago-gástrica amplia, sin colecciones ni masas vecinas. Leve dilatación del esófago hacia proximal. Esqueleto torácico sin lesiones de aspecto agresivo. Espondilosis dorsal. Focos de enostosis en primer arco costal derecho.

Impresión:
Estudio sin evidencia de diseminación torácica de primario conocido. Pequeños focos de vidrio esmerilado en el lóbulo superior derecho, posiblemente de origen inflamatorio. Enfisema pulmonar.